Tomografía computada de tórax

Descripción de hallazgos:
Árbol traqueo-bronquial principal permeable. Engrosamiento de las paredes bronquiales asociado a nódulos centrolobulillares y patrón de árbol en brote en segmento anterior del lóbulo superior derecho, lóbulo medio, segmento basal medial del lóbulo inferior derecho y basal anterior del lóbulo inferior izquierdo Atelectasia parcial del lóbulo medio y banda atelectásica en el segmento anterior del lóbulo superior derecho. No se observa imágenes de condensación ni nódulos mayores de 4 mm. No se observa derrame pleural en este estudio. Corazón de tamaño normal. Pericardio sin alteraciones. Placas cálcicas en arterias coronarias. Grandes vasos mediastínicos de trayecto y calibre normales. Ateromatosis aortica. Linfonodos mediastínicos e hiliar derecho levemente aumentados de tamaño. Esqueleto torácico sin lesiones traumáticas ni infiltrativas evidentes. Reservorio de quimioterapia en hemitórax izquierdo con extremo distal en vena cava superior.

Impresión diagnóstica:
Signos de bronquiolitis infecciosa bilateral. Atelectasia parcial del lóbulo medio.